TC de tórax

Hallazgos:
Tubo orotraqueal inmediatamente por sobre la carina.Extenso foco de condensación del lóbulo superior derecho, con cavitación hacia el aspecto más anterior y medial del segmento anterior. Hay otro foco de menor tamaño en el segmento superior del LID. Numerosos nódulos de márgenes irregulares, algunos de ellos confluentes, en los segmentos posteriores basales de ambos lóbulos inferiores, con algunas imágenes de árbol en brote e impactación mucosa circundantes. Engrosamiento peribronquial y septal de ambos lóbulos inferiores y prominencia de estructuras vasculares periféricas. Leve derrame pleural izquierdo y laminar derecho. Adenopatías mediastínicas, la de mayor tamaño paratraqueal derecha de 24 mm de diámetro mayor. Adenopatías hiliares bilaterales de hasta 8 mm. Corazón de tamaño normal. Aorta de calibre normal, con calcificaciones parietales. Nódulo tiroideo derecho calcificado, de 8 mm. Esqueleto torácico sin lesiones. Hígado de contorno nodular, con prominencia del caudado y del lóbulo izquierdo. Vesícula biliar con un cálculo calcificado de 44 mm. Leve ascitis. Aparentes várices perigástricas.

Impresión:
Extenso foco de condensación en el lóbulo superior derecho, con cavitación en su aspecto anterior, con otro en el segmento superior del LID y múltiples nódulos en ambos lóbulos inferiores que impresionan también de origen infeccioso. No es posible descartar una neoplasia subyacente. Adenopatías mediastínicas e hiliares. Derrame pleural bilateral. Signos de daño hepático con hipertensión portal dado por ascitis. Colelitiasis. Nódulo tiroideo derecho.